HALLAZGOS:
Árbol tráqueo-bronquial principal permeable. Pulmones bien insuflados, no se identifica compromiso intersticial, ni imágenes de condensación. Se observa algunos nódulos pulmonares, al menos 6, el mayor de 5mm, sólidos, no calcificados, localizados en el segmento lateral del lóbulo medio, basal anterior derecho, en la língula y en segmentos basales lateral y posterior del lóbulo inferior izquierdo. No se observa derrame pleural, tampoco neumotórax. No se observa linfonodos mediastínicos ni hiliares aumentados de tamaño, en este estudio realizado sin uso de contraste endovenoso. Corazón de tamaño normal. Grandes vasos mediastínicos de trayecto y diámetro normal. Origen común desde al arco aórtico del tronco braquiocefàlico y de la arteria caròtida común izquierda. No hay derrame pericárdico. Remanente tìmico, de densidad normal. Incidentalmente se observa signos de esteatosis hepàtica.

IMPRESIÓN DIAGNÓSTICA:
Pequeños nódulos pulmonares bilaterales.